Descripción de hallazgos: Árbol traqueo-bronquial principal permeable. Divertículos traqueales sin cambios. Pulmones sin imágenes de condensación ni nódulos. Superficies pleurales y pericardio sin alteraciones. Corazón de tamaño normal. Grandes vasos mediastínicos de trayecto y calibre normales. No se observa linfonodos mediastínicos aumentados de tamaño. Hiperplasia tímica, sin cambios. Aumento de tamaño tiroideo. Esqueleto torácico sin lesiones traumáticas ni destructivas.
Impresión diagnóstica: Examen sin evidencia de diseminación de primario conocido en el tórax y sin cambios.